TOMOGRAFÍA COMPUTADA DE TÓRAX

HALLAZGOS:
Árbol tráqueo-bronquial principal permeable. Grandes vasos mediastínicos de trayecto y calibre normal. Placas de calcio en la pared aórtica. Leve enfisema pulmonar paraseptal. No se observan focos de condensación. Nodulo subpleural homogéneo, redondeado, bien definido de 6 mm en segmento anterior-medial de lóbulo inferior izquierdo. No se observa derrame pleural. Linfonodos mediastínicos de tamaño normal. Corazón de tamaño normal.

IMPRESIÓN DIAGNÓSTICA:
Nódulo pulmonar izquierdo de naturaleza indeterminada.